Informe de TC de tórax

Hallazgos:
Árbol traqueo bronquial principal permeable. Pequeños divertículos traqueales distales. Dilatación focal de la tráquea proximal por relajación de su pared posterior. Pulmones de volumen conservado. Estructuras vasculares mediastínicas no presentan alteraciones. No se observa linfonodos mediastínicos aumentados de tamaño. Cámaras cardíacas de tamaño normal.